TC DE TÓRAX

ANTECEDENTES CLÍNICOS:
Control CA de colon.

HALLAZGOS:
Vía aérea central permeable. Leve dilatación de las ramas centrales de ambas arterias pulmonares y de cámaras cardíacas derechas. En el lóbulo superior izquierdo se identifican dos pequeños nódulos cavitados, no mayores de 5 mm. Pequeño nódulo periférico con calcificación central en el lóbulo superior derecho, de aproximadamente 6 mm de diámetro. Finas bandas atelectásicas en los lóbulos inferiores. No se observa linfonodos mediastínicos aumentado de tamaño. Engrosamiento nodular del istmo tiroideo. Catéter de quimioterapia ingresando vía yugular derecha con su extremo distal en vena cava superior.

IMPRESIÓN DIAGNÓSTICA:
Pequeños nódulos pulmonares cavitados en el lóbulo superior derecho. Nódulo con calcificación central de aspecto benigno en el lóbulo superior derecho. Leve dilatación de ramas centrales de la arteria pulmonar.